Informe de TC de tórax
Hallazgos: Árbol tráqueo-bronquial principal permeable. Signos de lobectomía superior derecha y parcial del lóbulo medio. No se observa foco de condensación. Múltiples nódulos y masas de distribución aleatoria en ambos campos pulmonares, de centro hipodenso, varios de similar tamaño y algunos de menor tamaño y con mayor cavitación que en estudio previo, a modo de ejemplo, nódulo en el lóbulo superior izquierdo mide 20 mm (previamente 28 mm), un nódulo del segmento anterior del lóbulo superior izquierdo disminuyó de 31 a 27 mm (imagen 96), otro nódulo del segmento basal lateral del lóbulo inferior derecho ha disminuido de 22 a 15 mm y un nódulo peribroncovascular del segmento basal posterior del lóbulo inferior derecho ha disminuido de 18 a 11 mm. La masa en el segmento basal medial del lóbulo inferior izquierdo, que contacta la superficie mediastínica, con extensión hiliar y mediastínica mide actualmente 61 x 50 mm (previamente 78 x 65 mm). Persiste el engrosamiento nodular irregular pleural izquierdo asociado a leve derrame pleural, de similar cuantía. No se identifica neumotórax. Superficies pericardica sin alteraciones. Corazón de tamaño normal. Grandes vasos mediastínicos de calibre habituales. No se observa linfonodos mediastínicos mayores de 10 mm. Esqueleto torácico sin lesiones infiltrativas. Catéter de quimioterapia con reservorio en la región supraclavicular derecha con extremo distal del catéter en vena cava superior,
Impresión: Nódulos y masas pulmonares bilaterales, varios de menor tamaño respecto a examen previo. Resto sin cambios.